Tomografía computada de tórax

Descripción de hallazgos:
Traquea y bronquios permeables, de calibre normal. No se observan focos de condensación. Nódulo de 3 mm en segmento apical del lóbulo superior derecho. Ateroma calcificado en el lóbulo inferior izquierdo. Opacidades lineales de aspecto atelectásico basal bilateral. Superficies pleurales normales. Grandes vasos de configuración normal. Arteria pulmonar aumentada de calibre, mide 33 mm. Placas de ateroma calcificada en aorta y arterias coronarias. Corazón aumentado de tamaño, dependiente de las cavidades izquierdas. Pericardio normal. Linfonodos mediastínicos sin alteraciones.

Impresión:
Pequeño nódulo pulmonar derecho de naturaleza indeterminada. Cardiomegalia. Aumento de calibre del tronco de la arteria pulmonar. Ateroesclerosis aórtica y coronaria.